Informe de TC de tórax

Hallazgos:
Árbol tráqueo-bronquial principal permeable. Engrosamiento parietal mal delimitado de la tráquea distal, y los bronquios principales especialmente el derecho, que no disminuye el calibre del lumen, y se asocia a adenopatías captantes de contraste en la región subcarinal y paratraqueal, lo que no era evidente en el estudio precedente. Opacidad nodular peribroncovascular en el segmento apical del lóbulo superior derecho, de 7 mm de diámetro mayor (imagen 70), con un área focal de atrapamiento aéreo adyacente, y otra de similares características en lóbulo inferior izquierdo (imagen 116) sin cambios respecto a estudio previo. Se ha resuelto el foco de condensación en segmento basal anterior del lóbulo inferior derecho. Persisten atelectasias en el segmento basal anterior del lóbulo inferior derecho y subsegmentaria en el lóbulo superior izquierdo. Grandes vasos mediastínicos de trayecto y calibre normales. Superficie pleural y pericardio sin alteraciones. No se observa derrame pleural. Corazón de tamaño normal. No se observan lesiones óseas traumáticas ni destructivas. Catéter venoso central derecho con extremo distal en la vena cava superior.

Impresión:
Se ha hecho evidente engrosamiento de la pared en tráquea distal y bronquios proximales, especialmente a derecha, así como adenopatías regionales, sugerente de proceso inflamatorio - Infeccioso. No se observa aparición de opacidades pulmonares.